ANTECEDENTES CLINICOS: Esclerodermia. Árbol traqueo bronquial principal permeable. Bronquiectasias cilíndricas en ambos lóbulos superiores, lóbulo medio y lóbulos inferiores, en algunas zonas asociadas a densidad centrolobulillar con aspecto de impactación mucosa de la vía aérea pequeña En el lóbulo superior derecho se observa algunas imágenes aisladas de enfisema paraseptal. Densidades irregulares focales en el segmento anterior del lóbulo superior derecho, compatibles con un foco de fibrosis. Imágenes semejantes se observan en el segmento lateral del lobulo medio y lingular inferior. También se observa algunas densidades reticulares irregulares focales en el lóbulo inferior derecho, yuxtadiafragmáticas asociadas a bronquiectasias por tracción compatible con foco de fibrosis. Escasas densidades en vidrio esmerilado en ambas bases pulmonares de aspecto inespecífico. Cámaras cardiacas de tamaño normal. Calcificaciones en arterias coronarias. Cámaras cardiacas de tamaño normal. Dilatación del esófago.